TC de tórax

Hallazgos:
Tráquea y bronquios principales permeables. Diminución de densidad y tamaño de los focos en vidrio esmerilado pulmonares bilaterales, agregándose solo un pequeño foco en el segmento anterior de lóbulo superior derecho. Se asocia discreta engrosamiento intersticial liso en lóbulos superiores. Disminución significativa del derrame pleural izquierdo, persistiendo leve cantidad intracisural y en el aspecto basal lateral y posterior de la cavidad pleural, con Pigtail posicionado en relación a este último. Mayor reexpansión parcial del lóbulo inferior izquierdo, persistiendo algunas atelectasias subsegmentarias No se identifican imágenes de condensación. Corazón de tamaño normal. Grandes vasos mediastínicos de calibre y trayecto conservados. No se han agregado adenopatías mediastínicas ni axilares. Catéter venoso derecho con extremo distal en vena cava superior. Resto sin cambios significativos.

Impresión:
Derrame pleural izquierdo con pigtail pleural, de significativa menor cuantía. En general se observa diminución de densidad y tamaño de los focos de vidrio esmerilado respecto al control previo, un pequeño foco en el LSD.